Tomografía computada de tórax
Hallazgos: Se obtiene adecuada opacificación de la arteria pulmonar y sus ramas. No se observan defectos de llene en el árbol arterial pulmonar compatibles con trombos. Tronco de la arteria pulmonar de 30 mm de diámetro. Cámaras cardiacas de tamaño conservado, con relación VD/VI < 1. Calcificaciones coronarias. Se ha resuelto el derrame pericárdico. Aorta torácica de calibre con placas ateromatosas en arco aórtico y aorta descendente. Algunas placas ateromatosas se extienden a los troncos supraaórticos. No se observa derrame pleural significativo. Árbol traqueo-bronquial principal permeable. Tráquea tortuosa en su tercio proximal. Pulmones sin focos de condensación ni nódulos sospechosos. Persiste el engrosamiento septal y las densidades reticulares de predominio periférico y en relación a las cisuras, asociado a algunas opacidades en vidrio esmerilado y focos relleno alveolar hacia la periferia. Se asocian numerosas bronquiolectasias y bronquiectasias de predominio en lóbulos inferiores, língula y lóbulo medio, que parecen haber aumentado al comparar con estudio previo. Quiste aéreo de 11mm adyacente a la cisura mayor en el lóbulo inferior derecho. Linfonodos mediastínicos menores de 10mm. Resto del estudio sin nuevos hallazgos.
Impresión: Examen sin evidencias de tromboembolismo pulmonar. Resolución del derrame pericárdico. Enfermedad pulmonar intersticial fibrosante que ha progresado respecto a estudio de abril de 2020. Ateromatosis coronaria, aórtica y supra aórtica.